TC DE TÓRAX
HALLAZGOS: Arbol traqueobronquial principal permeable. Grandes vasos mediastínicos de trayecto y calibre normal. Pulmones bien insuflados, sin imágenes de condensación. En el segmento superior del lóbulo inferior izquierdo se observan dos nódulos totalmente calcificados de 15 y 6 mm. En el mismo segmento se observa una imagen ovalada, densa, de 15 mm compatible con broncocele. No se observa derrame pleural. No se observan linfonodos mediastínicos aumentados de tamaño. Corazón de tamaño normal.
IMPRESIÓN: Nódulos pulmonares calcificados izquierdos de características benignas. Pequeño broncocele en el segmento superior del lóbulo inferior izquierdo.